INFORME DE TC DE TÓRAX

HALLAZGOS:
Traquea y bronquios principales permeables. Enfisema centrolobulillar y paraseptal, de predominio bi apical y bulas superiores, sin cambios. Prótesis esofágica que esófago toráxico hasta unión gastro esofágica, adyacente a su aspecto lateral derecho, en relación a masa sólida subcarinal descrita en examen previo se identifica colección hidroaérea de 12 x 3,5 x 4,1 cm en sus ejes mayores, sugerente de filtración desde prótesis esofágica. Derrame pleural loculado derecho de 14 x 4,1 cm. Con algunas burbujas de aire en su interior asociado a condensación atelectásica basal derecha. Bandas atelectasicas en lóbulo medio y basales derechas. Grandes vasos mediastínicos de trayecto y calibre conservado. Corazón de tamaño normal. Pericardio sin alteraciones. Placas de ateroma calcificadas en aorta torácica, ramas supraaorticas y arterias coronarias. Adenopatías mediastinicas, prevasculares, pre traqueales y en ventana aorto pulmonar de hasta 11 mm de diámetro menor.

IMPRESIÓN:
Colección hidroaérea en relación a masa del mediastino posterior, que pudiese estar en contexto de filtración de prótesis esofágica. Derrame pleural loculado derecho asociado a condensación atelectásica basal ipsilateral. Adenopatías mediastinicas. Enfisema pulmonar.